Informe de TC de tórax
Descripción de hallazgos: Vía aérea principal permeable. No se observa focos de condensación. Persiste nódulo sólido subpleural de 4 mm en el segmento posterior de lóbulo superior derecho (imagen 82), sin cambios significativos desde 2018, con aspecto de linfonodo intrapulmonar No han aparecido nuevos nódulos. No se observa derrame pleural. Corazón de tamaño normal. Pericardio sin alteraciones. Grandes vasos mediastínicos de trayecto y calibre normales. No se observan adenopatías mediastínicas. Adenopatías axilares derechas de hasta 21 mm, que también están presentes desde 2018. Calcificación cervical baja izquierda infratiroidea, sin cambios. Esqueleto torácico sin evidencia de lesiones traumáticas ni destructivas. Pequeña hernia hiatal por deslizamiento.
Impresión: Adenopatías axilares derechas sin cambios. Hernia hiatal.